Informe de TC de tórax
Hallazgos: Árbol tráqueo-bronquial principal permeable. Grandes vasos mediastínicos de trayecto y calibre normal. Pulmones bien insuflados, sin imágenes de condensación ni nódulos. No se observa derrame pleural. No se observa linfonodos mediastínicos aumentados de tamaño. Corazón de tamaño normal. Imagen nodular de 18 mm en lóbulo tiroideo izquierdo.
Impresión: Sin hallazgos sugerentes de diseminación secundaria en el tórax. Nódulo tiroideo izquierdo.